Tomografía computada de tórax
Hallazgos: Árbol traqueobronquial principal permeable. Pequeños nódulos pulmonares bilaterales, el mayor de 4 mm en el segmento anterior del lóbulo superior derecho. Enfisema centrolobulillar y paraseptal bilateral, mayor en lóbulos superiores. Imagen quística aérea paracardiaca de 20 mm en el lóbulo superior derecho Pequeño foco de condensación y atelectasia periférico en segmento anterior del lóbulo superior izquierdo. Superficies pleurales y pericárdicas sin alteraciones. No se observa derrame pleural. Corazón de tamaño normal. Calcificaciones en arterias coronarias. Grandes vasos mediastínicos de trayecto y calibre normales. Ateromatosis aórtica y de troncos supraaórticos, especialmente en el origen de la arteria subclavia izquierda. No se observan linfonodos mediastínicos aumentados de tamaño.
Impresión diagnóstica: Pequeños nódulos pulmonares de naturaleza indeterminada. Enfisema pulmonar. Pequeño foco de condensación y atelectasia en lóbulo superior izquierdo. Ateromatosis aórtica, coronaria y de troncos supraaórticos.